TC de tórax
Hallazgos: Árbol traqueo-bronquial principal permeable. Escasa secreciones bronquiales en tráquea. Múltiples opacidades pulmonares bilaterales en vidrio esmerilado, de distribución predominantemente periférica y algunas peribroncovasculares, que comprometen todos los lóbulos pulmonares, con mayor predominio en las regiones inferiores, y pequeños focos de condensación periféricos en el segmento posterior del LID. Se observan múltiples nódulos de diferentes tamaños en ambos lóbulos superiores, todos presentan gruesas calcificaciones, excepto uno perihiliar derecho de márgenes espiculados de 17 mm que retrae ambas cisuras, todos se asocian a bandas parenquimatosas retráctiles y bronquielectasias de aspecto fibrocicatriciales. Superficies pleurales y pericardio sin alteraciones. Corazón de tamaño normal. Grandes vasos mediastínicos de trayecto y calibre normales. Tronco de la arteria pulmonar mide 28 mm. Como variante arteria vertebral izquierda nace del arco aórtico. Se observan defectos de llene centrales parcialmente oclusivos, desde la división lobar de ambas arterias pulmonares extendiéndose por ramas lobares y segmentarias para ambos lóbulos superiores, inferiores y LM compatibles con trombos agudos. No se observan linfonodos mediastínicos aumentados de tamaño. Esqueleto torácico sin lesiones de aspecto agresivo.
Impresión: Tromboembolismo pulmonar multilobar bilateral de aspecto agudo y sin signos de sobrecarga derecha. Hallazgos pulmonares concordantes con neumonía multifocal de etiología viral en evolución. Considerar COVID y CMV en el diagnóstico diferencial. Nódulos pulmonares parcialmente calcificados asociados a cambios fibrocicatriciales en lóbulos superiores. Nódulo no calcificado perihiliar izquierdo que se sugiere controlar con TC en 3-6 meses.